Informe de TC de tórax
Descripción de hallazgos: Árbol traqueobronquial principal de calibre conservado y permeable. Como variante anatómica se identifica una vena cava izquierda persistente, que desemboca en el seno coronario. No se observan masas pulmonares. El nódulo del segmento medial del lóbulo medio, se encuentra sin cambios respecto a estudio previo. El nódulo del segmento superior del lóbulo inferior izquierdo, también se encuentra sin cambios respecto a estudio previo. Nódulo de 4 mm en el segmento basal anterior del lóbulo inferior derecho, sin cambios respecto a estudio previo. No se observa derrame pleural ni neumotórax. Finas bandas atelectásicas planas bibasales. Pequeñas imágenes de enfisema centrolobulillar. Aorta torácica y troncos arteriales supraaórticos de calibre normal. Tronco de arteria pulmonar aumentado de diámetro, mide hasta 33 mm. Corazón de tamaño normal, sin derrame pericárdico. No se observan linfonodos mediastínicos mayores a 10 mm.
Impresión: Nódulos pulmonares sin cambios. Enfisema centrolobulillar. Dilatacion de la arteria pulmonar, que puede traducir hipertensión pulmonar. Vena cava izquierda persistente.